Informe de TC de tórax

Hallazgos:
Adecuado contraste de la arteria pulmonar y sus ramas principales. No se observa defectos de llene compatibles con trombos. Tronco arteria pulmonar de calibre normal, mide 29 mm. Las ramas pulmonares principales encuentran permeables. Disminución leve de calibre de la rama para el lóbulo inferior derecho hasta 6.5 mm y estenosis severa de una pequeña rama segmentaria posterior del lóbulo superior derecho hasta 2 mm , con leve dilatación postestenótica, asociadas a la presencia de ganglios hiliares no calcificados. Corazón aumentado de tamaño, a expensas de las cámaras izquierdas. El VI mide 57 mm de diámetro. El VD es de tamaño normal, sin hipertrofia significativa. No se observa derrame pericárdico. Prótesis valvular aórtica y prótesis en la aorta ascendente. La aorta torácica conserva su calibre y presenta algunas calcificaciones parietales, así como en los troncos supraaórticos. Linfonodos mediastínicos de tamaño normal. Linfonodos hiliares bilaterales de hasta 7 mm en el lóbulo inferior derecho. No se observa derrame pleural. Vía aérea principal permeable. No se observa focos de condensación. Atelectasias subsegmentarias en lóbulo medio y lóbulo inferior derecho. Pequeños nódulos pulmonares bilaterales de hasta 4 mm. No se observa nódulos sospechosos. Nódulo paracisural izquierdo de 7 mm, parcialmente calcificado. Tiroides aumentada de tamaño. Alambres de esternotomía continuos. No se observan lesiones óseas destructivas. Imágenes hipodensas hepáticas de hasta 16 mm de aspecto quístico.

Impresión diagnóstica:
Sin evidencias de tromboembolismo pulmonar agudo ni crónico. Estenosis leve de arteria pulmonar lobar inferior derecha y estenosis focal severa de pequeña rama segmentaria posterior del LSD, asociado a ganglios no calcificados aumentados de tamaño en los hilios probablemente en el contexto de un proceso fibrosante hiliar, tal como la silicosis. Micronódulos pulmonares que podrían estar en este mismo contexto. Ateromatosis aórtica. Cambios quirúrgicos de reemplazo valvular aórtico - aorta ascendente. Bocio difuso. Dilatación e hipertrofia del VI.